INFORME DE TC DE TÓRAX
HALLAZGOS: Árbol traqueo-bronquial principal permeable. Engrosamiento bronquial bilateral. Sin imágenes de condensación. Imagen nodular subpleural apical del LSD de 9 mm, con leve retracción pleural y algunas calcificaciones periféricas (imagen 59, serie 1). Otro nódulo sólido de 4 mm en el segmento basal lateral del LID (imagen 246, serie 1). Leve engrosamiento intersticial y leve retículo bilateral de predominio derecho, periférico y peribroncovasculares, con escasas bronquiolectasias por tracción. Atelectasias subsegmentarias en el lóbulo medio. Mínimo enfisema centrolobulillar. Superficie pericárdica sin alteraciones. Corazón de tamaño aumentado, a expensas de las aurículas. Grandes vasos mediastínicos de trayecto y calibre normales. Extensa elongación y ateromatosis calcificada de la aorta y los velos valvulares, de las coronarias, de troncos supra-aórticos y en el origen de la arteria vertebral izquierda. No se observa linfonodos mediastínicos aumentados de tamaño. Esqueleto torácico sin lesiones traumáticas ni infiltrativas evidentes. Pequeños nódulos hipodensos tiroideos bilaterales.
IMPRESIÓN DIAGNÓSTICA: Enfermedad intersticial pulmonar leve, con algunos elementos de fibrosis. Nódulos pulmonares derechos. Ateromatosis aórtica y coronaria.